Hallazgos:
Vía aérea principal permeable. No se observa focos de condensación ni nódulos pulmonares sospechosos. No se observa derrame pleural. Grandes vasos mediastínicos permeables y de calibre normal. Corazón de tamaño normal. No se observa adenopatías mediastínicas, axilares ni hiliares. Esqueleto torácico sin lesiones destructivas.

Impresión diagnóstica:
Sin hallazgos patológicos.